TC de tórax
Hallazgos: Persiste la cavidad aérea periférica de paredes anfractuosas en el lóbulo inferior derecho comunicada con ramas bronquiales subsegmentarias y con la cavidad pleural. La cavidad pleural se observa comunicada con el retroperitoneo. Discreto aumento del neumotórax derecho con importante engrosamiento de la pleura visceral, que posiblemente impide la reexpansión pulmonar. El árbol traqueo bronquial principal se observa permeable. No se observa linfonodos mediastínicos aumentados de tamaño. Cámaras cardiacas de tamaño normal.